Tomografía computada de tórax
Antecedentes clínicos: Cáncer gástrico operado, se compara con scanner de octubre de 2017.
Hallazgos: Vía aérea principal permeable. No se observa condensaciones ni nódulos mayores de 5 mm. Persisten los signos de bronquiolitis constrictiva en el LII. Se han resuelto los signos de bronquiolitis del lóbulo medio. Grandes vasos mediastínicos permeables y de calibre conservado. Reservorio en hemitórax anterior derecho, con extremo distal de catéter en vena cava superior. Corazón de tamaño normal, no se observa derrame pericárdico. No se observa adenopatías. Pequeño nódulo hipodenso tiroideo derecho. Signos de esófago - entero anastomosis, sin masas adyacentes. No se observa derrame pleural. Persiste lesión ósea de aspecto no agresivo del noveno arco costal posterior derecho.
Impresión: Sin evidencias de diseminación secundaria. Resto sin cambios significativos.